Descripción de hallazgos: Vía aérea central permeable. Pequeño traqueocele posterolateral derecho. Reexpansión significativas de las atelectasias derechas. Atelectasias subsegmentarias bilaterales. No se observan focos de condensación ni nódulos sospechosos. Pequeños nódulos subpleurales y pericisurales derechos sin cambios. Se ha resuelto el derrame pleural derecho. Corazón de tamaño normal. Pericardio fino. Grandes vasos mediastínicos de calibre normal. Origen de arteria vertebral izquierda directamente en arco aórtico como variante. Defecto de llenado periférico en la vena yugular izquierda, compatible con pequeño trombo. Catéter venoso yugular derecho con extremo distal en aurícula derecha, también se identifica un defecto de llene periférico adyacente a su recorrido por la vena yugular derecha. Sonda enteral con extremo distal infradiafragmático. Adenopatías de la cadena mamaria interna derecha de hasta 14 mm y epipericárdicas de hasta 10 mm. Resto sin cambios.
Impresión: Resolución del derrame pleural derecho. Significativa reexpansión de las atelectasias derechas. Adenopatías epipericárdicas y en cadena mamaria interna derecha. Pequeños trombos periféricos en venas yugulares internas.